Hallazgos:
Vía aérea principal permeable. Bronquiectasias cilíndricas en el lóbulo medio y lóbulo inferior izquierdo. Atelectasia parcial del lóbulo inferior derecho. Derrame pleural bilateral moderado derecho y leve a izquierda, que impresiona de similar cuantía que en cortes valorable del tórax en scanner de abdomen del 5 de enero. No se identifica nódulos pulmonares sospechosos. Grandes vasos mediastínicos de calibre conservado, con calcificaciones parietales aórticas y en troncos supraaórticos. Corazón de tamaño normal. No se observa derrame pericárdico. Linfonodos mediastínicos de tamaño normal, algunos calcificados, así como en el hilio derecho. Glándula tiroides aumentada de tamaño, a expensas de nódulos heterogéneos bilaterales. Esqueleto torácico sin lesiones infiltrativas.

Impresión:
Derrame pleural bilateral, mayor a derecha. Bronquiectasias bilaterales. Bocio nodular. Ateromatosis aórtica.